Informe de TC de tórax

Descripción de hallazgos:
Árbol traqueo-bronquial principal permeable. No se observa imágenes de condensación ni nódulos sospechosos. Nódulos calcificados de 2 mm en el lóbulo superior derecho, benignos. Tenue retículo su pleural bilateral de predominio basal y asociado a engrosamiento septal. No se observa un canal. Patrón de atenuación en mosaico pulmonar bilateral. No se observa derrame pleural. Leve derrame pericárdico. Corazón de tamaño aumentado. Ateromatosis cálcica de arterias coronarias. Grandes vasos mediastínicos de trayecto normal. Ateromatosis cálcica aórtica y de vasos supraaórticos. Aumento de calibre del tronco arteria pulmonar hasta 34 mm. No se observa adenopatías mediastínicas. Alteración difusa de la densidad ósea, con acuñamientos vertebrales dorsales y lumbares multisegmentarios. Adecuado alineamiento del muro vertebral posterior. Reacción perióstica en el arco anterior de la décima costilla izquierda.

Impresión:
Signos tomográficos de hipertensión pulmonar. Enfermedad pulmonar difusa con mínima fibrosis, sin caracteres de especificidad. Cardiomegalia. Leve derrame pericárdico. Ateromatosis cálcica aorto-coronaria y de vasos supraaórticos. Alteración difusa de la densidad ósea, con aplastamientos vertebrales multisegmentarios y reacción perióstica costal izquierda, que puede ser de origen neoplásico.